Tomografía computada de tórax
Descripción de hallazgos: Tubo traqueal a 43 mm de la carina. Bronquios principales permeables. Tenue dilatación bronquial cilíndrica hacia ambos lóbulos superiores. Condensación y tenue vidrio esmerilado en las porciones dependientes de los lóbulos inferiores, que se asocian a retracción de los estructuras broncovasculares. No se observa derrame pleural. Corazón de tamaño normal. No se observa derrame pericárdico. Grandes vasos mediastínicos de trayecto y calibre normal. No se observan linfonodos aumentados de tamaño. Esqueleto torácico sin lesiones óseas destructivas. Leve enfisema de partes blandas supraclaviculares. Lesión hipodensa renal derecha, de aspecto quístico, mide 11 mm.
Impresión: Condensaciones y vidrio esmerilado de ambos lóbulos inferiores, sugieren compromiso inflamatorio/infeccioso. Leve enfisema de partes blandas supraclaviculares. Imagen quística renal derecha.